HALLAZGOS:
Examen técnicamente adecuado, con buena opacificación de la arteria pulmonar y sus ramas. No se observan defectos de llene en el árbol arterial pulmonar compatibles con trombos. Tronco de la arteria pulmonar de 24 mm de diámetro. Cámaras cardiacas de tamaño conservado, con relación VD/VI < 1. Grandes vasos mediastínicos sin alteraciones. Árbol traqueo-bronquial principal permeable. Pulmones hipoinsuflados, con fenómenos hipoventilatorios en ambas bases pulmonares y foco de condensación basal derecho, de aspecto atelectásico Placas de ateroma caclificada en aorta torácica. Leve aumento de linfonodo paratraqueal derecho, mide 15 mm. Leve derrame pleura bilateral, mayor al derecha. Esqueleto torácico sin lesiones traumáticas ni infiltrativas evidentes.

IMPRESIÓN:
Examen sin evidencias de tromboembolismo pulmonar. Leve derrame pleura bilateral, mayor al derecha. Foco de condensación basal derecho, de aspecto atelectásico. Adenopatía mediastínica, inespecífica. Ateromatosis cálcica de aorta torácica.